TOMOGRAFÍA COMPUTADA DE TÓRAX
HALLAZGOS: Se obtiene adecuado contraste a nivel de la arteria pulmonar. Se observan múltiples defectos de llene ocupando la mayor parte del lumen de la rama principal derecha con extensión lobar, y a izquierda, comprometiendo la lingula, ramas del lóbulo inferior y parcialmente las ramas segmentarias del lóbulo superior, con aumento del diámetro de sus vasos. El tronco de la arteria pulmonar presenta un diámetro de 3.2 cm. El ventrículo derecho se observa aumentado de tamaño con respecto al izquierdo, presentando un diámetro de hasta 6.5 cm. en su eje axial, en comparación al izquierda que mide 2.0 cm., asociado a incurvación paradojal del tabique. Dilatación de la aurícula derecha. Aorta de trayecto y calibre habitual. Pequeñas burbujas aéreas en las venas braquiocefálicas. Dos pequeños focos de condensación en el lóbulo inferior derecho. Árbol tráqueo bronquial principal permeable.
IMPRESIÓN: Signos de TEP reciente bilateral de rama principal derecha y ramas lobares izquierdas. Signos de sobrecarga del ventrículo derecho.